Tomografía computada de tórax
Hallazgos: Árbol traqueo-bronquial principal permeable. No se observan imágenes sugerentes de fístula central. Se ha retirado el tubo pleural. Ha aumentado el hidroneumotórax derecho organizado, con lóculos en regiones no dependientes; por ejemplo, el aspecto anterior del LSD. La pleura se observa engrosada y presenta realce con el medio de contraste. Se han agregado focos de condensación parcialmente confluentes en la base derecha y se han hecho más extensas las atelectasias del lóbulo medio y lóbulo inferior derecho. Pulmón izquierdo sin alteraciones. Corazón presenta ventrículo pequeño, tubulares y aumento de tamaño de ambas aurícula especialmente la derecha. Engrosamiento no calcificado del pericardio de la región anterior alcanza el espesor de 7 mm. Sin derrame pericárdico significativo. Han aumentado de tamaño las adenopatías mediastínicas, la de mayor tamaño paratraqueal inferior derecha de 14 mm. Persisten las adenopatías cervicales, la de mayor tamaño supraclavicular derecha de 17 mm, sin variaciones significativas en comparación con estudio previo. Grandes vasos mediastínicos de calibre y trayecto normales Enfisema de partes blandas que compromete la región cervical axilar y toracoabdominal a derecha, de menor magnitud que estudio previo. El resto del estudio no presenta otros cambios significativos que consignar.
Impresión diagnóstica: Empiema pleural derecho, loculado, ha aumentado el contenido líquido y gas respecto a tomografía previa. Focos neumónicos basales derechos. Engrosamiento significativo del pericardio, cambios morfológicos del corazón que sugieren pericarditis constrictiva, se sugiere estudio complementario con ecocardiografía y eventual resonancia cardíaca. Adenopatías mediastínicas y cervicales, sin cambios